Informe de TC de tórax

Descripción de hallazgos:
Árbol tráqueo-bronquial principal permeable. Tronco de la arteria pulmonar de calibre normal. Dilatación de la aorta descendente. Mide 4 cm en su segmento proximal y 3 cm hacia distal. Presenta abundantes placas calcificadas y no calcificadas en sus paredes. . Enfisema paraseptal . Bandas atelectásicas en língula y en base pulmonar derecha. No se observa nódulos pulmonares sospechosos. No se observa derrame pleural. Nódulo paratraqueal superior derecho de 12 mm de diámetro. Impresiona corresponder a nodulo exofítico dependiente del polo inferior del lóbulo tiroideo derecho que se insinúa en mediastino superior. Corazón de tamaño normal. Calcificaciones en arterias coronarias.

Impresión:
Leve enfisema paraseptal. Ateromatosis calcificada aortica y coronaria. Ectasia de aorta descendente. Nodulo paratraqueal superior derecho, aparentemente tiroideo.